INFORME DE TC DE TÓRAX
HALLAZGOS: Estudio limitado por artefacto de movimiento e hipoinsuflación. Tráquea y bronquios principales permeables. Pulmones hipoinsuflados. Engrosamiento todo en las paredes bronquiales del lóbulo inferior derecho y condensación - Atelectasia del lóbulo inferior izquierdo. Áreas en vidrio esmerilado en ambos lóbulos superiores. Leve derrame pleural bilateal, mayor a izquierda. No se observan Sin nódulos sospechosos ni neumotórax. No se observa linfonodos mediastínicos mayores de 10 mm. Linfonodo paratraqueal derecho de 7 mm. Corazón de tamaño aumentado. Sin derrame pericárdico. Tronco pulmonar de calibre aumentado, mide 34 mm. Los restantes grandes vasos mediastínicos de trayecto y calibre normal. Ateromatosis calcificada aortocoronaria. Esqueleto torácico sin lesiones infiltrativas ni traumáticas evidentes. Dispositivo de marcapasos bicameral en región pectoral izquierda con electrodos en aurícula y ventrículo derechos.
IMPRESIÓN: Engrosamiento de las paredes bronquiales del LID y condensación - Atelectasia del LII que pueden ser de origen inflamatorio infeccioso. Derrame pleural bilateral leve. Cardiomegalia. Ateromatosis aortocoronaria. Dilatación del tronco pulmonar.